HALLAZGOS: Árbol traqueo-bronquial principal permeable. Pulmones con adecuada insuflación. No se observa focos de condensación ni nódulos. Superficies pleurales y pericardio sin alteraciones. Corazón de tamaño normal. Grandes vasos mediastínicos de trayecto y calibre normales. Calcificaciones coronarias especialmente en la DA proximal. No se observa linfonodos mediastínicos aumentados de tamaño. Esqueleto torácico sin lesiones infiltrativas. Espondilosis dorsal.
IMPRESIÓN: Sin evidencia de diseminación torácica. Ateromatosis cálcica de arterias coronarias.